TC de tórax

Hallazgos:
Examen limitado por artefacto de movimiento respiratorio (se realizó en dos intentos) 1.1 Grado de calcificación (0-3)* Aorta ascendente 2 Arco aórtico 3 Score de Agatston valvular aórtico 2386 UA 1.2 Mediciones raíz y aorta ascendente 1.2.1 Anillo valvular aórtico Calcificación:3 Medidas: Diámetro máximo 26 mm Diámetro mínimo 19.6 mm Perímetro 74,2 mm Área de anillo 394 mm² Válvula aórtica tricúspide, con velos engrosados y calcificados 1.2.2 Raíz aortica y aorta ascendente Calcificación grado 2. Medidas: Senos de Valsalva: 26.7 mm x 25.5 mm x 24 mm. Unión sino-tubular: 24.7 mm. Diámetro máximo aorta ascendente 31.7 mm. Altura CI - anillo: 10 mm Altura CD-anillo: 12 mm Inmediatamente inferior al anillo valvular se inicia un aneurisma sacular del septo interventricular membranoso en el tracto de salida del VI, que protruye hacia el VD a través de un cuello de 10 mm, diámetro del aneurisma de 19 mm., sin signos de rotura. 1.3 Arco aórtico Grado enfermedad 3 Placas móviles: no 2. Ventrículo izquierdo: Diámetro en sístole: 45 mm. Diámetro en diástole: 27 mm. Grosor de pared: 18 mm. Tabique interventricular: 16.8 mm. 3. Aurícula izquierda: Área: 25.7 cm2. 1.4 ANGULO MEJOR PROYECCION DE TRABAJO RAO 11° CAUD 1° 1. AORTA ABDOMINAL Aorta y sus ramas viscerales permeables, con marcada ateromatosis mixta predominantente calcificada. Diam min mm. AAA: no Grado de calcio . Dos arterias renales izquierdas, ambas con placas de ateroma que estenosa hasta un 50%. Arteria renal izquierda, comunicada sin estenosis significativas. 2. EJES ILIOFEMORALES: Arterias femorales comunes, iliacas comunes y externas de amplitud suficiente, con calcificaciones leves, a derecha tortuosas. DERECHO IZQUIERDO Diam min Calcio Tortuosidad Diam min Calcio Tortuosidad Iliaca común 9mm 2 2 9,6mm 2 1 Iliaca externa 7.6mm 0 3 8.7mm 0 1 Femoral común 7.2mm 0 1 7.3mm 0 1 DEFINICIONES Grado calcificación: 0=ausente, 1=leve, 2=moderado, 3=severo (anillo concéntrico). Troncos supraaórticos: Origen común del tronco braquiocefálico derecho y carótida común izquierda. Todos los vasos supraaórticos se observan permeables. Placa hipodensa en el origen de la arteria subclavia izquierda que no determina estenosis significativa. OTROS HALLAZGOS: Corazón aumentado de tamaño forma global. Marcapasos en el espesor del tejido celular subcutáneo de la región pectoral izquierda con dos electrodos continuos cuyos extremos terminales se encuentran en la orejuela y ventrículo derechos. Se asocia a leve enfisema y aumento atenuación de las partes blandas pectorales adyacentes. Calcificaciones extensas en vasos coronarios, con stent en el segmento proximal de la arteria CD. Hernia hiatal con ascenso de parte del fondo gástrico al tórax. Hígado, bazo, páncreas y suprarrenales, de forma y tamaño normales Vía biliar dilatada 10 mm en colédoco distal, sin un factor obstructivo evidente. Vesícula biliar no visualizada. Riñones de forma y tamaño normales. Pequeñas cicatrices renales bilaterales. Quiste renales de aspecto simple izquierdos. Divertículos de colon sin signos de complicación.

Impresión:
Acceso iliofemorales permeables y de amplitud suficiente. Aneurisma sacular subvalvular del tracto de salida del VI. Extensa enfermedad ateromatosa mixta de aorta y sus ramas principales según lo descrito, con estenosis de un 50% en arterias renales derechas. Cardiomegalia global. Ateromatosis de vasos coronarios con stent en segmento proximal CD.